Tomografía computada de tórax
Descripción de hallazgos: Se logra adecuada opacificación de arteria pulmonar y ramas segmentarias. Se observa defecto de llene sugerente de trombo en rama subsegmentaria basal lateral del LII. Arteria pulmonar aumentada de calibre, mide 4 cm a nivel de la bifurcación. Aumento de tamaño de las cámaras cardiacas, con relación VD/VI menor a 1. Calcificaciones de planos valvulares áortico y mitral. Vía venosa central yugular derecha con su extremo distal en vena cava superior. Grandes vasos mediastínicos de trayecto y calibre normales, con placas de ateroma calcificadas. Árbol tráqueo-bronquial principal permeable con tubo endotraqueal bien situado. Pulmones hipoinsuflados. Derrame pleural bilateral de leve cuantía con condensación de segmentos basales posteriores bilaterales. No se observa linfonodos mediastínicos aumentados de tamaño. Sonda enteral en esófago avanzada al abdomen. Nódulo de 18 mm contactando el aspecto posterior del lóbulo tiroideo derecho.
Impresión diagnóstica: TEP de rama para el segmento basal lateral del lóbulo inferior izquierdo. Cardiomegalia. Leve derrame pleural bibasal con atelectasia condensante de segmentos basales bilaterales. Nódulo de aparente origen tiroideo derecho. Se sugiere evaluación ecográfica.